Tomografía computada de tórax
Hallazgos: Árbol tráqueo-bronquial principal permeable. Grandes vasos mediastínicos de trayecto y calibre normal. Aorta de calibre conservado, sin evidencias de disección. No se observa defectos de llene en el lecho arterial pulmonar. Pulmones bien insuflados, sin sombras de condensación ni nódulos. No se observa derrame pleural. No se observa linfonodos mediastínicos aumentados de tamaño. Corazón de tamaño normal. Pequeños quistes corticales en el riñón derecho.
Impresión: Examen negativo para diseccion aortica y tromboembolia pulmonar.